Informe de TC de tórax

Descripción de hallazgos:
Árbol tráqueo-bronquial principal permeable. Grandes vasos mediastínicos de trayecto y calibre normal. Nódulo calcificado de 3mm de diámetro en segmento apicoposterior del lóbulo superior izquierdo. Nódulo de 7mm de diámetro con atenuación en vidrio esmerilado, en segmento superior del lóbulo inferior derecho No se observa derrame pleural. No se observa linfonodos mediastínicos aumentados de tamaño. Corazón de tamaño normal. Estructura ósea sin alteraciones

Impresión diagnóstica:
Nódulo calcificado de características benignas Nódulo con atenuación en vidrio esmerilado en segmento descrito, de características indeterminadas, sin cambios significativos respecto a examen previo